TC de tórax

Hallazgos:
Se logra adecuado contraste a nivel de arteria pulmonar y ramas segmentarias. No se observan defectos de llene sugerentes de trombos. Arteria pulmonar de calibre normal a nivel de la bifurcación. Cámaras cardiacas de tamaño normal, sin desviación de septo y con relación VD/VI menor a 1. Árbol tráqueo-bronquial principal permeable. Grandes vasos mediastínicos de trayecto y calibre normales. Vía venosa central yugular izquierda, con su extremo distal en vena cava superior. Pulmones regularmente insuflados, sin imágenes de condensación. Derrame pleural bilateral moderada a derecha y mínimo a izquierda, con atelectasia de segmentos basales bilateral. No se observa linfonodos mediastínicos aumentados de tamaño. Sonda enteral en esófago con extremo en estomago. Leve cantidad de liquido peritoneal en hemiabdomen superior.

Impresión:
Examen sin evidencias de tromboembolismo pulmonar. Moderado derrame pleural derecho con atelectasia de segmentos basales, y leve derrame pleural izquierdo. Leve cantidad de líquido libre intraabdominal en hemiabdomen superior